INFORME DE TC DE TÓRAX

HALLAZGOS:
Se observa artefacto de movimiento respiratorio. Tráquea y bronquios permeables. No se observan focos de condensación. Areas aisladas de retículo subpleural en segmento lateral de lóbulo medio y en segmento basal anterior de lóbulo inferior derecho. No se observan nódulos mayores a 5 mm. No se observa derrame pleural ni pericárdico. Corazón de tamaño normal alto. Tronco de arteria pulmonar mide 35 mm de diámetro. Grandes vasos mediastínicos de configuración normal. Placas de ateroma en la pared aórtica y tenues placas cálcicas en arterias coronarias Placa ateroma en el origen de la arteria simple izquierda. No se observan linfonodos mediastínicos aumentados de tamaño. No se observan lesiones óseas destructivas o infiltrativas.

IMPRESIÓN:
Dilatación de arteria pulmonar. Leves cambios fibróticos en la base derecha. Aterosclerosis aórtica y coronaria